TC de tórax

Descripción de hallazgos:
Árbol traqueobronquial principal permeable. Pulmones parcialmente insuflados. Leve derrame pleural bilateral mayor a derecha y atelectasia adyacente en ambos lóbulos inferiores. Leve ascenso del hemidiafragma derecho. Banda atelectásicas subsegmentarias en el lóbulo inferior izquierdo y língula. Algunas áreas de vidrio esmerilado que impresionan en el contexto de hipoinsuflación. No se observan focos de condensación ni nódulos sospechosos. Aorta torácica y arteria pulmonar de calibre conservado. Placas de ateroma en la pared aórtica y en el territorio coronario izquierdo. Corazón de tamaño normal. No se observan adenopatías hiliares o mediastínicas. Pequeña hernia hiatal por deslizamiento. Esqueleto torácico sin lesiones.

Impresión:
Leve derrame pleural bilateral y atelectasias basales.